Informe de TC de tórax
Descripción de hallazgos: Tráquea y bronquios principales permeables. Sin condensaciones pulmonares. Finas atelectasias subsegmentarias bibasales. Nódulos pulmonares calcificados menores a 5 mm. No se identifican nódulos pulmonares sospechosos. Pleura y pericardio sin alteraciones. Corazón aumentado de tamaño. Placas de ateroma calcificadas en aorta y coronaria. No se identifican linfonodos mediastínicos ni hiliares mayores de 10 mm. Sin lesiones óseas destructivas. Pequeña hernia hiatal por deslizamiento. Lesión esplénica hipodensa de 5 mm. Dilatación de la vía biliar intrahepática.
Impresión diagnóstica: Nódulos pulmonares calcificados menores a 5 mm, de naturaleza indeterminada. Cardiomegalia. Hernia hiatal por deslizamiento. Dilatación de la vía biliar intrahepática.